Informe de TC de tórax
Hallazgos: Árbol traqueo-bronquial principal permeable. Múltiples nódulos pulmonares sólidos, ya visualizados en exámenes previos, todos ellos estables en número y tamaño. a Los de mayor tamaño a derecha, de 9 mm, ubicados en el segmento apical del lóbulo superior, (previo 9 mm) (serie 1, imagen 74), y otro de 8 mm en el segmento posterior del mismo lóbulo, (previo 8 mm) (serie 1, imagen 142). A izquierda los de mayor tamaño de 7 mm, en el segmento ápico posterior (previo 7 mm) (serie 1, imagen 82) y otro subpleural de 13 mm en segmento superior del lóbulo inferior (previo 14 mm) (serie, imagen 128) No se observa derrame pleural ni pericárdico. Corazón de tamaño normal. Grandes vasos mediastínicos de trayecto y calibre conservados. Ateromatosis parcialmente calcificada aórtica, en el origen de los vasos supraaórticos y coronarias. Aumento de tamaños de las adenopatías mediastínicas, a nivel paratraqueal inferior derecha, mide en su eje menor 12 mm (previo 9 mm). Aumento de tamaño de adenopatías hiliares derechas, con contenido hipodenso en su interior, de 23 mm (previo 19 mm) y otra de 19 mm (previo 17), de similares características. No se observan adenopatías hiliares izquierdas Persisten pequeñas imágenes osteoblásticas en la apófisis izquierda de T9 y en escápula derecha (HU 1414), con aspecto de enostosis. Sobredistensión de vesícula biliar. Dilatación de la vía biliar intra y extrahepática de hasta 10 mm en el hepatocolédoco.
Impresión: Nódulos pulmonares sólidos bilaterales, estables en número y tamaño. Adenopatías mediastínicas e hiliares de mayor tamaño que en examen previo. Ateromatosis aorto-coronaria Dilatación de la vía biliar intra y extrahepática, sin factor obstructivo evidente.